TC DE TÓRAX

HALLAZGOS:
Examen técnicamente adecuado, con buena opacificación de la arteria pulmonar y sus ramas. Defecto de llene en rama de la arteria pulmonar para el segmento basal anteromedial del LII, no asociado a dilatación vascular. Tronco de la arteria pulmonar de calibre conservado, mide 27 mm. Cámaras cardiacas de tamaño conservado, con relación VD/VI < 1. Grandes vasos mediastínicos de trayecto y calibre conservados No se observan linfonodos mediastínicos aumentados de tamaño. Superficies pleurales y pericardio sin alteraciones. Árbol traquebronquial principal permeable. Banda atelectásica basal izquierda. Pulmones sin imágenes de condensación ni nódulos sospechosos. Esqueleto torácico sin lesiones destructivas ni infiltrativas evidentes.

IMPRESIÓN:
Tromboembolismo pulmonar de una rama segmentaria del lóbulo inferior izquierdo, sin signos de sobrecarga ventricular derecha.